Tomografía computada de tórax
Hallazgos: Múltiples adenopatías cervicales inferiores, supra e infraclaviculares, en ambas axilas, y en los compartimentos mediastínicos paratraqueal, prevascular y subcarinal, además de ambos hilios pulmonares. Los de mayor tamaño a nivel de la axila izquierda alcanza 20 mm. La vía aérea central es permeable. Los pulmones están poco insuflados, presentando opacidades lineales y pequeños focos de condensación periféricos en ambos lóbulos inferiores, y língula. Derrame pleural bilateral laminar. Derrame pericárdico de moderada cuantía, alcanzando un espesor de 10 mm. Corazón y grandes vasos del mediastino de calibre y trayecto normales.
Impresión: Extensas poliadenopatías mediastínicas e hiliares, axilares bilaterales, y cervical inferior, consistente con cuadro linfoproliferativo. Derrame pleural bilateral de leve cuantía y derrame pericárdico moderado. Pequeñas imagenes de relleno alveolar en ambas bases pulmonares, inespecíficas.